Tomografía computada de tórax
Descripción de hallazgos: Árbol traqueo-bronquial principal permeable. Dilatación del bronquio segmentario anterior del lóbulo superior derecho, asociado a banda atelectásica rodeada de vidrio esmerilado. Impactaciones mucosas en la vía aérea distal del lóbulo medio y leve engrosamiento bronquial difuso. Banda atelectásica basal derecha y otra lingular inferior. No se observa foco de condensación ni nódulos pulmonares. Superficies pleurales y pericardio sin alteraciones. Corazón de tamaño normal. Calcificaciones en el anillo mitral. Grandes vasos mediastínicos de calibre conservado. Calcificaciones parietales aórticas. Linfonodos calcificados en grupos ganglionares subaórtico e hiliares bilaterales. No se observa adenopatías mediastínicas, hiliares ni axilares. Esqueleto torácico sin lesiones traumáticas ni infiltrativas evidentes. Espondilosis dorsal. Nódulo tiroideo izquierdo posterior hipodenso de aproximadamente 12 mm. Disminución difusa de la densidad hepática. Hernia de la pared abdominal anterior, parcialmente valorable, con contenido adiposo y asas intestinales.
Impresión: Atelectasias bilaterales. Ateromatosis aórtica. Nódulo tiroideo izquierdo. Esteatosis hepática difusa. Hernia de pared abdominal anterior.